TOMOGRAFÍA COMPUTADA DE TÓRAX
HALLAZGOS: Árbol traqueo-bronquial principal permeable, con engrosamiento difuso de las paredes. Pulmones sin imágenes de condensación. Persisten sin cambios en tamaño los nódulos del lóbulo inferior izquierdo, de hasta 3 mm, en el segmento superior (imagen 111) y en el segmento basal posterior (imagen 171), no han aparecido nuevos nódulos. Leve enfisema paraseptal. Sin derrame pleural ni neumotórax. Corazón de tamaño normal. Calcificaciones coronarias y en el anillo mitral. Nódulo hiperdenso de 9 mm en el tejido adiposo paracardíaco izquierdo, sin cambios. No se observa derrame pericárdico. Grandes vasos mediastínicos de trayecto normales. Placas ateromatosas calcificadas en el arco aórtico. Signos de trombosis venosa crónica yugular interna y braquiocefálica derecha similar al estudio previo. Leve dilatación de arterias bronquiales que se dirigen al hilio pulmonar derecho. No se observan linfonodos mediastínicos aumentado de tamaño. Esqueleto torácico sin lesiones infiltrativas. Secuelas de fracturas costales anteriores derechas. Catéter con reservorio en región pectoral derecha con extremo distal de la vena cava superior. Pequeña hernia hiatal por deslizamiento.
IMPRESIÓN: Estabilidad en tamaño de los nódulos pulmonares izquierdos. Enfisema pulmonar leve. Ateromatosis aórtica y coronaria. Trombosis venosa crónica yugular interna y braquiocefálica a derecha.